TOMOGRAFÍA COMPUTADA DE TÓRAX

HALLAZGOS:
Adecuado contraste de la arteria pulmonar principal y sus ramas. No se observa defectos de llene sugerentes de trombos. El tronco arteria pulmonar se encuentra muy dilatado, así como sus ramas principales, la arteria alcanza un diámetro de 44 mm. Corazón con aumento de tamaño de las cámaras derechas, relación VD/VI mayor de 1. No se observa derrame pericárdico. Calcificaciones en arterias coronarias y en el anillo mitral. Calcificaciones parietales aórticas y en troncos supraaórticos. No se identifica adenopatías mediastínicas. Persisten extensas bronquiectasias quísticas y cilíndricas y engrosamientos pleuropulmonares en los lóbulos superiores, mayores a derecha, de aspecto secuelar. Otras imágenes nodulares calcificadas y bandas parenquimatosas periféricas en los lóbulos inferiores. Una de las bronquiectasias quísticas de lóbulo superior derecho (imagen 73, serie 2), presenta contenido con densidad partes blandas en su interior, hallazgo ya presente en 2012. Patrón de atenuación en mosaico pulmonar bilateral, con menor número de estructuras vasculares en las áreas hipodensas. Esqueleto torácico sin lesiones infiltrativas.

IMPRESIÓN:
Sin evidencias de tromboembolismo pulmonar. Signos de hipertensión pulmonar severa. Patrón de atenuación en mosaico pulmonar bilateral, que puede estar dado por hipertensión pulmonar y/o bronquiolitis constrictiva. Cambios de aspecto secuelar tuberculoso bilaterales. Posible micetoma del lóbulo superior derecho. Ateromatosis aortocoronaria.